TC de tórax
Descripción de hallazgos: Cánula de traqueostomía bien posicionada. Leve cantidad secreciones ocupando una pequeña parte del lumen de la tráquea distal y el bronquio izquierdo, bronquios lobares y segmentarios permeables. El patrón de relleno alveolar pulmonar difuso ha disminuido significativamente respecto a tomografía del 23 de agosto, persistiendo foco de consolidación en los segmentos basales del lóbulo inferior izquierdo, y opacidades reticulares en el resto de los campos pulmonares. Tubo pleural dirigido a vértice derecho, sin observar neumotórax significativos en este examen, tampoco se observa derrame pleural. Aorta y arteria pulmonar de calibre normales, corazón de tamaño conservado. Sin derrames pleural, ni pericárdico. Dos sondas por esófago torácico con extremo distal dirigido a abdomen.
Impresión: Control de neumonía multifocal que muestra disminución significativa del patrón de relleno alveolar con respecto a tomografía previa. No se ve opacidades pulmonares nuevas. Resto sin cambios.